Informe de TC de tórax

Hallazgos:
Árbol traqueo-bronquial principal permeable. Bronquiectasias cilíndricas en el segmento basal posterior del LII. Pulmones adecuadamente insuflados, sin imágenes de condensación ni nódulos mayores de 4 mm. Se identifican tres nódulos sólidos de hasta 3 mm en LSD (im 40, 54 y 80), inespecíficos. Estos no son evidentes en estudio previo, sin embargo ambos estudios son parcialmente comparables debido al diferente grosor de corte. Superficies pleurales y pericardio sin alteraciones. Corazón de tamaño normal. Calcificaciones coronarias. Aorta y arteria pulmonar de calibre normal. No se observan adenopatías mediastínicas. Esqueleto torácico sin lesiones traumáticas ni infiltrativas.

Impresión:
Pequeños nódulos pulmonares derechos de naturaleza indeterminada. Bronquiectasias del LII, sin cambios. Ateromatosis coronaria.